HALLAZGOS:
Examen técnicamente adecuado, con buena opacificación de la arteria pulmonar y sus ramas. No se observan defectos de llene en el árbol arterial pulmonar compatibles con trombos. Tronco de la arteria pulmonar de 25 mm de diámetro. Relación VD/VI < 1. Ambos valores en rango normal. Aorta torácica de calibre y trayecto conservado en todos sus segmentos. El resto de los grandes vasos mediastínicos no muestra alteraciones. No se observan linfonodos mediastínicos aumentados de tamaño. Corazón de tamaño normal. Pericardio sin alteraciones. Leve derrame pleural izquierdo denso, con características de hemotórax. Cuatro elementos metálicos ovalados en la cavidad pleural izquierda (imágenes 149 y 161) y uno en la derecha (imagen 186). Árbol traqueo-bronquial principal permeable. Pulmones regularmente insuflados. Elemento metálico ovalado en el segmento anteromedial del lóbulo inferior izquierdo (imagen 139), asociado a opacidades reticulares, en vidrio esmerilado y bandas lineales atelectasicas subsegmentarias de predominio en los segmentos basales del lóbulo inferior izquierdo. Esqueleto torácico sin lesiones. Múltiples elementos metálicos ovalados ubicados en el tejido celular subcutáneo y muscular en la región dorsolumbar y dorsal lateral bilateral.

IMPRESIÓN:
Trauma penetrante, con cuerpo extraño in situ, del lóbulo inferior del pulmón izquierdo, asociado a signos de contusión pulmonar y leve hemotórax ipsilateral. Cuerpos extraños en ambas cavidades pleurales. Múltiples cuerpos extraños en las partes blandas dorsolumbares.